Informe de TC de tórax

Descripción de hallazgos:
Árbol tráqueo-bronquial principal permeable. Pulmones bien insuflados, sin imágenes de condensación. Atelectasia subsegmentaria lingular. Pequeños nodulos pulmonares solidos bilaterales estables en tamaño. Opacidad focal en vidrio esmerilado de 7 mm en el segmento anterior del lóbulo superior derecho, no visible en examen previo. No se observa derrame pleural. No se observa linfonodos mediastínicos aumentados de tamaño. Corazón de tamaño normal. Grandes vasos mediastínicos de trayecto y calibre normales. Calcificaciones coronarias. Nódulos de Schmorl en los cuerpos vertebrales dorsales. Clips quirúrgicos en el lecho vesicular.

Impresión:
Nódulos pulmonares sólidos de aspecto benigno (mas de dos años estables en tamaño) Opacidad focal en vidrio esmerilado del lóbulo superior derecho de naturaleza indeterminada, no visible en examen previo. Se sugiere controlar en 3 meses. Calcificaciones coronarias.